TC DE TÓRAX
HALLAZGOS: Examen limitado por artefactos de movimiento durante la adquisición. Tubo de traqueostomía bien posición. Árbol tráqueo-bronquial principal permeable. Severo derrame pleural bilateral que provoca atelectasia pasiva de ambos lóbulos inferiores y lingula. Numerosos nódulos pulmonares bilaterales distribuídos al azar de hasta 10 mm en la língula. Grandes vasos mediastínicos de trayecto y calibre normal, sin cambios. Corazón de tamaño normal. Defectos de llene en ambos ventrículos y dudoso en la aurícula derecha que pueden corresponder a implantes secundarios o trombos. Linfonodos mediastínicos paratraqueales inferiores de hasta 10 mm. Adenopatías supraclaviculares. Derrame pericárdico.
IMPRESIÓN: Derrame pleural bilateral severo que provoca atelectasia global de ambos lóbulos inferiores. Nódulos pulmonares que pueden corresponder a implantes secundarios. Linfonodos mediastínicos aumentados de tamaño. Defectos de llene ventricular bilateral que pueden corresponder a implantes secundarios o trombos. Derrame pericárdico. Ateromatosis aortocoronaria.